HALLAZGOS: Se logra adecuada representación de la arteria pulmonar, la que es de calibre normal a nivel de su tronco principal, no se observa defectos de llene endoluminales sugerentes de trombos. A nivel del parénquima pulmonar no observo focos de condensación. No se observa derrame pleural ni neumotórax. Linfonodos mediastínicos de tamaño dentro de límites normales. Corazón de tamaño normal. La relación entre el diámetro del ventrículo derecho y el ventrículo izquierdo es menor a 1. No se observa derrame pericárdico. Aorta torácica de calibre normal, con escasa placas ateromatosas parietales. En relación al esófago toráxico, se visualiza algunas burbujas de gas en relación a su pared y una pequeña burbuja que podría estar localizada extraesofágica, adyacente a su pared anterior. No se identifica colecciones a este nivel.
IMPRESIÓN DIAGNÓSTICA: Examen negativo para tromboembolismo pulmonar. Los hallazgos descritos en relación al esófago podrían corresponder a signos de rotura esofágica. Correlacionar con antecedes.